Informe de TC de tórax
Hallazgos: Via aérea principal permeable. Pulmones bien insuflados, sin imágenes de condensación. Los nódulos pulmonares en control no presentan cambios significativos, el nódulo lobulado del segmento posterior del lóbulo superior derecho mide 9 mm, el nódulo del segmento basal derecho que media 5 mm ha disminuido levemente de tamaño, el nódulo del segmento basal izquierdo mide 7 mm. No se observa derrame pleural. Grandes vasos mediastínicos de trayecto y calibre normal. Corazón de tamaño normal. No se observa derrame pericardico. Catéter reservorio con extremo distal en vena cava superior. No se observa linfonodos mediastínicos aumentados de tamaño.
Impresión: Control de nodulos pulmonares sin cambios significativos.